Hallazgos: Vía aérea central permeable. Bronquiectasias cilíndricas y varicosas bilaterales. Foco de condensación de lóbulo inferior derecho, que tras la administración de medio de contraste, presenta extensas imágenes redondeadas hipodensas en su espesor, compatibles con zonas de abscedación o necrosis, aparentemente comunicada a la cavidad pleural. Pequeños focos de condensación periféricos en língula y lóbulo inferior izquierdo. Densidades irregulares con leve retracción del parénquima circundante en los lóbulos superiores de aspecto residual asociadas a tenues opacidades en vidrio esmerilado circundantes de aspecto inflamatorio. Moderado derrame pleural derecho asociado a engrosamiento y realce de la pleura. Nódulos pulmonares izquierdos, el mayor de ellos cavitado de 13 mm. Grandes vasos mediastínicos de trayecto y calibre conservados, con algunas placas de ateroma parcialmente calcificadas parietales aórticas. Leve aumento de tamaño del ventrículo derecho. Linfonodos mediastínicos de tamaño normal. Linfonodos hiliares derechos de 14 mm. Pequeñas imágenes hipodensas hepáticas de hasta 5 mm que pudieran corresponder a quistes. Engrosamiento difuso de las glándulas suprarrenales. Estómago parcialmente distendido, en estas condiciones llama la atención engrosamiento parietal del fondo. Linfonodos retroperitoneales aumentados de tamaño. Quistes renales bilaterales de hasta 20 mm a derecha.
Impresión: Neumonía abscedada del lóbulo inferior derecho asociada a moderado derrame pleural complicado. Pequeños focos de condensación pulmonares izquierdos. Nódulos pulmonares izquierdos de naturaleza indeterminada. Ateromatosis cálcica aórtica. Engrosamiento parietal gástrico que se sugiere estudiar dirigidamente. Engrosamiento de las glándulas SSRR.